Descripción de hallazgos:
Árbol tráqueo-bronquial principal permeable. Tubo endotraqueal con extremo distal insinuado en bronquio fuente derecho. Focos de condensacion periférico basal derecho y condensación basal atelectasia izquierda subpleural. Bandas atelectásicas en lingula y lóbulo medio. Leve derrame pleural izquierdo. No se observa neumotórax. No se observa linfonodos mediastínicos aumentados de tamaño. El tronco de la arteria pulmonar de calibre límite superior. Relación VD/VI es menor a 1. Aorta de trayecto y calibre normal. Corazón de tamaño normal. Sonda enteral con extremo distal en abdomen. Via venosa central yugular derecha con extremo distal insinuado en vena cava superior.

Impresión diagnóstica:
Focos de condensación bibasales. Leve derrame pleural izquierdo.